INFORME DE TC DE TÓRAX

DESCRIPCIÓN DE HALLAZGOS:
Un nódulo pulmonar que media 9 mm en el examen previo, ubicado en la língula, actualmente no se visualiza, dado que se aprecia un foco de consolidación pulmonar en este segmento. Se compararon los nódulos ubicado en los siguientes segmentos (medición anterior en paréntesis): · Superior del lóbulo inferior derecho: 4.8 mm (4.7 mm). · Lateral del lóbulo inferior derecho: 6.1 mm (5.2 mm). · Lateral del lóbulo inferior izquierdo: 6.3 mm (5.2 mm). · Anterior del lóbulo superior izquierdo: 4.2 mm (3.4 mm). No se observa aparición de nuevos nódulos pulmonares. Grandes vasos de calibre normal. Corazón de tamaño normal. Linfonodos mediastínicos sin alteraciones. Placas calcificadas en la aorta y las arterias coronarias.

IMPRESIÓN:
Pequeños nódulos pulmonares, que muestran leve aumento de tamaño al comparar con estudio de agosto del 2010. Foco de condensación en la língula.